TC de tórax
Descripción de hallazgos: Se logra adecuado contraste a nivel de arteria pulmonar y ramas segmentarias. No se observan defectos de llene sugerentes de trombos. Arteria pulmonar a nivel de la bifurcación de calibre normal. Cámaras cardiacas de tamaño normal, sin desviación de septo y con relación VD/VI menor a 1. Árbol tráqueo-bronquial principal permeable. Grandes vasos mediastínicos de trayecto y calibre normal. Focos de relleno alveolar bilaterales, los mayores en segmento basal posterior de LII, en segmento lateral de LM y segmento basal lateral de LID.Se observa tres lesiones cavitadas de pared delgada en ambos pulmones, se localizan en los segmentos apical del LSD, basal anterior del LID y apicoposterior del LSI, la mayor de 11mm.Hallazgos en contexto de proceso infeccioso en evolución. Leve cantidad de derrame pleural bilateral, mayor a izquierda, con bandas atelectásicas asociadas. No se observa linfonodos mediastínicos aumentados de tamaño. Pequeñas linfoadenopatías hiliares bilaterales, posiblemente reactivas.
Impresión diagnóstica: Examen negativo para tromboembolismo pulmonar.